Informe de TC de tórax
Hallazgos: Tráquea y bronquios principales permeables, de calibre normal. Enfisema periférico de lóbulos superiores, asociado a patrón reticular basal periférico bilateral y opacidades en vidrio esmerilado que ha aumentado levemente respecto a control previo, especialmente en la língula. Masa de segmentos basales posteriores derechos, sin aumento de tamaño significativo respecto a examen previo actualmente mide 29 mm (previamente medía 28 mm). Ha aparecido un nódulo periférico de 7 mm en el segmento anterior del lóbulo superior, paracisural. Corazón de tamaño normal. Aorta torácica de calibre normal, con algunas placas ateromatosas calcificadas parietales. Adenopatía del hilio pulmonar derecho de similar tamaño que en examen previo (18 mm). No se observan linfonodos mediastínicos mayores a 10 mm. No se observa derrame pericárdico ni derrame pleural. Tronco de la arteria pulmonar de calibre normal (mide 25 mm). No se observan defectos de llenado de la arteria pulmonar ni de sus ramas principales y segmentarias.
Impresión diagnóstica: Masa pulmonar basal derecha sin aumento de tamaño significativo respecto a control previo, con aparición de un nódulo pulmonar superior derecho. Enfermedad intersticial difusa, con aumento del componente en vidrio esmerilado, ¿toxicidad a drogas?. Ateromatosis cálcica aórtica.